TC DE TÓRAX

HALLAZGOS:
Tráquea y parénquimas principales permeables. Calcificación parietal del tercio distal de la tráquea, bronquios principales y segmentarios. Engrosamiento parietal bronquial leve. Vidrio esmerilado bilateral, de predominio periférico y mayor en el lóbulo superior derecho. No se identifican focos de condensación. Algunos nódulos subpleurales calcificados, de aspecto benigno. No se identifica derrame pleural ni pericárdico. Calcificación pleural focal gruesa, de 8 mm, en relación al segmento superior del lóbulo inferior derecho. Corazón de tamaño conservado. Grandes vasos mediastínicos permeables y de calibre conservado. Pequeña placa de ateromatosis calcificada en el arco aórtico. No se identifican linfonodos mediastínicos, hiliares ni axilares aumentados de tamaño. Glándula tiroides levemente aumentada de tamaño. No se observan lesiones óseas traumáticas ni infiltrativas.

IMPRESIÓN DIAGNÓSTICA:
Opacidades en vidrio esmerilado de predominio derecho con mayor probabilidad inflamatorias. En el diagnóstico diferencial se sugiere considerar una neumonía covid. Ateromatosis aórtica.